Descripción de hallazgos:
Árbol tráqueo-bronquial principal permeable. En el parénquima pulmonar se advierte tenues opacidades en “vidrio esmerilado” de distribución peribronquial en segmento ápico posterior y anterior del lóbulo superior izquierdo, y algunos focos más escasos y más tenues en el lóbulo superior derecho. Hay un discreto engrosamiento en las paredes bronquiales difuso. En cortes en expiración no se demostró signos de atrapamiento aéreo. Linfonodo pre-aórtico a nivel de la ventana aorto-pulmonar, de 8 mm de diámetro menor. No observo engrosamiento pericárdico. Corazón de tamaño normal.

Impresión:
Focos de aumento de la densidad en “vidrio esmerilado” y leve engrosamiento de las paredes bronquiales, más probablemente en el contexto de un proceso inflamatorio o infeccioso. Linfonodo discretamente aumentado de tamaño a nivel de la ventana aorto-pulmonar, posiblemente reactivo.